Informe de TC de tórax
Hallazgos: Árbol traqueo bronquial principal permeable. No observo signos de enfermedad pulmonar intersticial ni áreas de fibrosis. Pequeños nódulos pulmonares de diámetros inferior a 3 mm no calcificado, en el segmento posterior del lóbulo superior derecho, segmento anterior del lóbulo superior izquierdo y segmento superior del lóbulo inferior derecho. Bronquiectasia cilíndrica en segmento lingular inferior. No hay áreas de condensación parenquimatosa. Aumento global de tamaño del corazón, dilatación de la aurícula izquierda, hay amplio contacto entre el ventrículo derecho y el esternón, particularmente a nivel del tracto de salida del ventrículo derecho, donde no se visualiza plano adiposo de clivaje retroesternal. Pericardio fino, sin derrame. Finas calcificaciones en arteria descendente anterior. Placas ateromatosas calcificadas en el arco aórtico y aorta descendente, de pequeño tamaño. La aorta torácica es de calibre normal. No observo adenopatías mediastínicas.
Impresión: Pequeños nódulos pulmonares de naturaleza probablemente benigna. Cardiomegalia, dilatación de la aurícula izquierda, contacto del tracto de salida del ventrículo derecho con la cara posterior del esternón. Discreta ateromatosis cálcica de la aorta torácica.